Tomografía computada de tórax

Descripción de hallazgos:
Árbol traqueo bronquial principal permeable. Leve a moderado enfisema de distribución sub pleural y el lóbulo superior. Opacidad parenquimatosa pulmonar mal delimitada en vidrio esmerilado a nivel del lóbulo superior izquierdo, asociado a una cavitación de unos 2 cm y múltiples imágenes quísticas de pequeño tamaño en su interior. Múltiples focos de aumento de la densidad “en vidrio esmerilado” de distribución centrolobulillar distribuidos en el lóbulo superior derecho e inferior izquierdo. Moderado neumotórax derecho, que determina leve desviación a izquierda de las estructuras mediastínicas. Leve derrame pleural bilateral. Enfisema de las partes blandas del hemitórax derecho, tubo de drenaje pleural ingresando por la pared torácica derecha con extremo distal dirigido hacia el vértice pulmonar derecho. Edema difuso comprometiendo el tejido celular subcutáneo, adiposo mediastínico y retro peritoneal.

Impresión diagnóstica:
Neumotórax derecho, con leve desplazamiento de estructuras mediastínicas a contra lateral. Múltiples opacidades parenquimatosas bilaterales, asociado a imágenes quísticas, plantea infección por germen oportunista. Leve enfisema pulmonar. Edema generalizado.